Tomografía computada de tórax
Antecedentes clínicos: Cirugía de recambio valvular aórtico y aorta ascendente en febrero de 2018. Obs tromboembolismo pulmonar.
Hallazgos: En el territorio vascular pulmonar no se observan defectos de llene que sugieran trombos. El tronco de la arteria pulmonar de calibre conservado. Corazón de tamaño normal. La relación VD - VI es menor de 1. Válvula aórtica protésica bien situada. No se observan signos sugerentes de aflojamiento o pseudoaneurisma. Aorta ascendente protésica permeable de calibre conservado. Líquido periprotésico, sin cambios inflamatorios adyacentes. Aorta de calibre conservado, sin hallazgos sugerentes de disección o hematoma. Algunas placas de ateroma no complicadas. Leve cantidad de líquido pericárdico en la región inferior. Clips quirúrgicos en la región anterior del mediastino. Tráquea y bronquios permeables. Banda atelectásicas subsegmentarias en los lóbulos inferiores y el lóbulo superior izquierdo. No se observa derrame pleural. Suturas metálicas esternales.
Impresión: Examen sin hallazgos sugerentes de tromboembolismo pulmonar. Prótesis valvular aórtica y de aorta ascendente. Líquido periprotésico en la aorta ascendente, posiblemente post-quirúrgico.